Informe de TC de tórax
Hallazgos: Árbol tráqueo-bronquial principal permeable. Grandes vasos mediastínicos de trayecto y calibre normal. Se compara con tomografía previa del 24.06.2009 y no se observa variación en el tamaño de los nódulos pulmonares bilaterales, los cuales no sobrepasan los 3 a 4 mm de diámetro. No han aparecido nuevos nódulos pulmonares. No se observa derrame pleural. No se observa linfonodos mediastínicos aumentados de tamaño. Corazón de tamaño normal.
Impresión: Pequeños nódulos pulmonares bilaterales, sin cambios con respecto a control previo.